Informe de TC de tórax

Descripción de hallazgos:
Se logra adecuada opacificación de tronco de arteria pulmonar y sus ramas. Son permeables, de calibre conservado, sin defectos de llenado visibles sugerentes de trombosis. Arteria subclavia izquierda con placa blanda que ocluye casi completamente el lumen arterial. Resto de los grandes vasos mediastínicos de trayecto y calibre normal. Árbol tráqueo-bronquial principal permeable. Persisten dos focos de condensación periféricos en lóbulo medio sin cambios con respecto a examen anterior. Pequeño nódulo calcificado de 3 mm en segmento singular de LSI. No se observa derrame pleural. No se observa linfonodos mediastínicos aumentados de tamaño. Corazón de tamaño normal, con hipertrofia mural apical de ventrículo izquierdo.

Impresión diagnóstica:
Examen sin evidencias tomográficas de tromboembolismo pulmonar. Focos de condensación periféricos en lóbulo medio. Estenosis significativa de arteria subclavia izquierda. Hipertrofia mural apical ventrículo izquierdo.